TC de tórax
Hallazgos: Árbol traqueo-bronquial principal permeable. Múltiples nódulos pulmonares de aspecto sólido, de bordes irregulares, bilaterales y difusos, distribuidos predominantemente en la periferia de ambos campos. Superficies pleurales lisas, sin derrame pleural. Grandes vasos mediastínicos de calibre conservado, permeables. Corazón de tamaño normal. Linfonodo paratraqueal superior derecho de 10mm. Resto de linfonodos sin alteraciones. Incidentalmente se ve un nódulo tiroideo izquierdo de 8 mm.
Impresión: Múltiples nódulos pulmonares bilaterales y difusos, sugerentes de implantes secundarios.